Hallazgos:
Masa mediastínica izquierda, de similar aspecto que en tomografía previa, heterogénea, con áreas hipodensas, con trayectos vasculares en su interior, la cual ha aumentado de tamaño, ocupando casi totalmente el campo pulmonar ipsilateral, comprimiendo la arteria pulmonar izquierda, bronquio principal izquierdo, aorta descendente y lóbulos superior e inferior izquierdo, similar a estudio previo. Masa paracardiaca izquierda de mayor tamaño, actualmente mide 56mm de diámetro mayor. Se observan numerosos nódulos pulmonares derechos descritos en examen previo, algunos presentan mayor tamaño a expensas de aparición de halo en vidrio esmerilado, el mayor de ellos en el segmento superior del lóbulo inferior derecho que mide 21 mm. Leve a moderado derrame pleural izquierdo, mayor que en examen previo. No se identifican adenopatías mediastínicas. Grandes vasos permeables, aunque desplazados a derecha, con disminución de calibre por compresión de vasos pulmonares. Corazón desplazado hacia anterior y a derecha, con disminución de diámetro de ambos ventrículos, sin cambios respecto a estudio anterior. Leve derrame pericárdico. No se observa lesiones óseas evidentes. Reservorio de quimioterapia subcutáneo sobre pectoral derecho con extremo distal contactando la pared anterior de la aurícula derecha.

Impresión diagnóstica:
Nódulos pulmonares derechos con halo en vidrio esmerilado, según lo descrito, que plantea como diagnóstico diferencial, aspergilosis pulmonar angioinvasiva versus metástasis hemorrágicas. Masa mediastínica izquierda, de mayor tamaño respecto a estudio previo. Derrame pleural izquierdo de mayor cuantía que examen previo. Leve derrame pericárdico. Resto de estudio sin hallazgos nuevos que consignar.